TOMOGRAFÍA COMPUTADA DE TÓRAX

HALLAZGOS:
Vía aérea principal permeable. No se identifican imágenes de condensación. No han aparecido nódulos pulmonares de carácter sospechoso. Persisten las tenues opacidades en vidrio esmerilado subpleural bilateral en el aspecto posterior de ambos lóbulos inferiores, que disminuyen parcialmente con el prono. Superficies pleurales y pericardio sin alteraciones. Grandes vasos mediastínicos de calibre y trayecto normales. Corazón de tamaño normal. No se identifican adenopatías mediastínicas ni axilares. Esqueleto torácico sin lesiones de aspecto destructivo ni infiltrativo evidentes.

IMPRESIÓN:
Examen sin evidencia de diseminación torácica de primario conocido. Tenues opacidades en vidrio esmerilado en ambos lóbulos inferiores, que disminuyen parcialmente con el prono, inespecíficas.